TC de tórax
Descripción de hallazgos: Árbol traqueo bronquial principal permeable. No se observa focos de condensación. Persiste nódulo pulmonar de base pleural en el segmento basal lateral del LID de 12 mm (imagen 223), de menor tamaño que en estudio previo. También persisten algunos micronódulos en relación a la superficie pleural del pulmón derecho, pero en menor cuantía. No se observa derrame pleural. Pequeña calcificación pleural anterior de lóbulo superior derecho, inespecífica. Corazón de tamaño normal. No se observa derrame pericárdico. Grandes vasos mediastínicos de calibre y trayecto normales. Adenopatías hiliares derechas de hasta 10 mm, también de menor tamaño que en estudio previo. No se observa linfonodos mediastínicos aumentados de tamaño. Esqueleto torácico sin lesiones traumáticas ni infiltrativas evidentes.
Impresión: Nódulo pulmonar derecho de menor tamaño que en examen previo. La asociación con micronódulos de distribución perilinfática y adenopatías hiliares derechas plantea el diagnóstico diferencial de enfermedad granulomatosa.